TOMOGRAFÍA COMPUTADA DE TÓRAX
HALLAZGOS: Examen técnicamente adecuado, con buen contraste de la arteria pulmonar y sus ramas. No se observan defectos de llene en el árbol arterial pulmonar. Tronco de la arteria pulmonar de 23 mm de diámetro. Grandes vasos mediastínicos de trayecto y calibre normal. No se observan imágenes compatibles con disección aórtica. Árbol tráqueo-bronquial principal permeable. Pulmones bien insuflados, sin sombras de condensación ni nódulos. No se observa derrame pleural ni neumotórax. No se observa linfonodos mediastínicos aumentados de tamaño. Corazón de tamaño normal. No se observan lesiones del esqueleto torácico.
IMPRESIÓN DIAGNÓSTICA: Examen negativo para TEP y disección aórtica.